Informe de TC de tórax

Descripción de hallazgos:
Tráquea y bronquios principales permeables. En el parénquima pulmonar no se observan focos de condensación ni signos de enfermedad intersticial. Superficies pleurales normales. Grandes vasos de configuración y calibre conservado. Ateromatosis aórtica. Corazón de tamaño normal. Linfonodo paraaórtico levemente aumentado de tamaño, de 9 mm de diámetro, con conservación de su hilio adiposo central normal.

Impresión diagnóstica:
Examen sin hallazgos significativos.